INFORME DE TC DE TÓRAX
DESCRIPCIÓN DE HALLAZGOS: Vía aérea principal permeable. No se observa focos de condensación ni nódulos pulmonares de carácter sospechoso.. Menor volumen del pulmón izquierdo. Engrosamiento septal periférico pulmonar bilateral asociado algunas opacidades reticulares, bandas parenquimatosas y escasas bronquiolectasias por tracción. No se observa panalización. Aumento de tamaño de la glándula tiroides. Grandes vasos mediastínicos permeables y de calibre normal. Corazón de tamaño aumentado por dilatación de la aurícula izquierda y de las cavidades derechas. No se observa derrame pericárdico. Placas de ateroma calcificadas y no calcificadas parietales aórticas y en troncos supraaórticos. No se observaron adenopatías ni lesiones óseas de aspecto agresivo.
IMPRESIÓN DIAGNÓSTICA: Signos de enfermedad pulmonar intersticial con algunos elementos de fibrosis. Ateromatosis aórtica. Bocio. Cardiomegalia.